Antecedentes: Hemoptisis.
Descripción de hallazgos: Tráquea y bronquios principales permeables. Pulmones bien expandidos. Focos en vidrio esmerilado y de rellene alveolar de predominio en lóbulos superiores. Corazón aumentado de tamaño de forma global. Arteria pulmonar aumentada de calibre el tronco alcanza 3,9 cm. No se identifican defectos de llene en tronco de la pulmonar, arterias principales ni segmentarias adecuadamente contrastadas. Aorta torácica de calibre normal, sin disecciones. Ateromatosis aórtica leve. Arterias bronquiales no dilatadas. En segmentos visibles de abdomen se identifica leve neumoperitoneo.
Impresión: Opacidades parenquimatosas pulmonares bilaterales que pueden estar en el contexto de hemorragia alveolar. Aumento de calibre de la arteria pulmonar que puede traducir cierto grado de hipertensión pulmonar. Cardiomegalia global leve. Ateromatosis aórtica. Neumoperitoneo leve.